Tomografía computada de tórax
Hallazgos: Árbol tráqueo-bronquial principal permeable. Pulmones adecuadamente insuflados No se observa focos de condensación. Nódulos pulmonares bilaterales, de similar ubicación y tamaño que en examen de Septiembre de 2015, no superan los 5 mm. Corazón de tamaño normal. Superficies pleurales y pericárdica sin alteraciones. Grandes vasos mediastínicos de calibre y trayecto conservado. No se observan linfonodos mediastínicos mayores de 10 mm de diámetro menor. Esqueleto torácico sin lesiones traumáticas ni destructivas evidentes. Presencia de escaso tejido tímico en el mediastino anterior. Lesión hipodensa hepática de 15 mm en el segmento IV, sin cambios.
Impresión: Pequeños nódulos pulmonares bilaterales sin cambios respecto al estudio previo.